TC DE TÓRAX
HALLAZGOS: Arbol traqueobronquial principal permeable. La lesión primaria ubicada en segmento posterior del lóbulo superior derecho presenta similares características morfológicas . Mide 34x 25. mm , sin variacion con respecto a control previo. Engrosamiento peribronquial bilateral central Enfisema centroacinar y paraseptal. En mediastino no se demuestra adenopatías. No se observa derrame pleural. No se observa lesiones óseas. Aorta y arteria pulmonar de calibre normal. Corazón de tamaño normal.
IMPRESIÓN DIAGNÓSTICA: Control de neoplasia pulmonar, estable en tamaño.